Tomografía computada de tórax

Hallazgos:
Traquea y bronquios principales permeables, de calibre conservado. Opacidades perifericas planas en seg,mentos apicales y bases pulmonares de aspecto residual. , Los nodulos pulmonares en control han disminuido de tamaño. No se han agregado nuevas lesiones. Estructuras vasculares permeables, de calibre conservado. Corazon de tamaño normal. No se observan linfonodos mediastinicos aumentados de tamaño. Hernia de Bochdalek izquierda con contenido graso. Lesiones osteoblásticas en cuerpos vertebrales de mayor tamaño en comparación con examen previo.